TC DE TÓRAX

DESCRIPCIÓN DE HALLAZGOS:
Cambios post quirúrgicos de pleuroneumonectomía derecha. La cavidad está ocupada por aproximadamente un 80% de líquido y un 20% de gas. Colgajo muscular en el tercio inferior del hemitórax derecho que ocluye parcialmente la ventana torácica, con salida de contenido líquido y gas hacia la pared torácica, de leve mayor cuantía que en examen previo. Arbol traqueo-bronquial principal izquierdo permeable. Pulmón izquierdo hipoinsuflado. Leve disminución de las opacidades en vidrio esmerilado de predominio peribroncovascular de probable naturaleza inflamatoria infecciosa. No se identifican focos de condensación ni nódulos mayores a 5 mm. Corazón de tamaño normal. Moderado derrame pericárdico sin cambios en comparación a examen previo. Grandes vasos mediastínicos de trayecto y calibre conservado. No se identifican linfonodos mediastínicos aumentados de tamaño. Esqueleto torácico sin lesiones destructivas, con resección de la 6° costilla derecha con un rasgo de fractura en la 5°, 7° y 8° costilla derecha. Lesiones focales hepáticas hipodensas sin cambios significativos en relación al estudio previo.

IMPRESIÓN:
Cambios post quirúrgicos de pleuroneumonectomía derecha, la sección diafragmática, pericárdica y 6° costilla derecha con leve disminución del gas intracavitario, respecto al estudio previo. Ventana torácica con oclusión parcial por colgajo muscular que determina salida de líquido y gas hacia el tejido intermuscular y celular subcutáneo, de mayor cuantía que en estudio previo.